Informe de TC de tórax

Descripción de hallazgos:
Examen técnicamente adecuado. Se identifica un defecto de llene central en las ramas arteriales para el segmento apical del lóbulo superior derecho. También se observa un trombo periférico a la arteria lingular superior. Tronco de la arteria pulmonar mide 27 mm de diámetro. Corazón aumentado de tamaño pensar las aurículas y del VD. La relación VD - VI es mayor de 1. Calcificaciones de vasos coronarios. Leve derrame pericárdico. Grandes vasos mediastínicos de calibre y trayecto conservados. Arterias bronquiales de calibre normal. Placas ateromatosas mixtas aórticas, algunas de ellas de morfología irregular. Árbol traqueo-bronquial principal permeable. Discreto engrosamiento de las paredes bronquiales bilaterales. Se identifican bronquiectasias y bronquilectasias con predominio en el segmento apical del lóbulo superior derecho, y en menor medida en el segmento apicoposterior del lóbulo superior izquierdo concordante con secuelas de TBC. Se observa leve patrón reticular con gradiente apicobasal, y de predominio subpleural. No se identifica panalización. Algunas áreas parcheadas con atenuación en vidrio esmerilado bilaterales, inespecíficas. Moderado enfisema paraseptal y centrolobulilar. Bandas fibróticas apicales derechas, de aspecto cicatricial. No se observa imágenes de condensación ni nódulos sospechosos. No se identifica derrame pleural. No se observan linfonodos mediastínicos aumentados de tamaño. Acuñamiento de la séptima vértebra torácica. No se observa lesiones traumáticas ni infiltrativas evidentes. Marcada osteopenia difusa. Colelitiasis como hallazgo incidental.

Impresión:
Hallazgos compatibles con tromboembolismo pulmonar, que puede corresponder a un proceso subagudo o crónico. Cardiomegalia. Signos de sobrecarga ventricular derecha. Leve derrame pericárdico. Enfisema pulmonar moderado. Ateromatosis aórtica y de vasos coronarios.